Informe de TC de tórax
Hallazgos: Árbol traqueo-bronquial principal permeable. Moderado enfisema centrolobulillar y paraseptal de predominio en lóbulo superiores. Múltiples nódulos sólidos parenquimatosos de hasta 5 mm, algunos calcificados, que comprometen el parénquima y las superficies pleurales de los lóbulos superiores y los segmentos superiores de los lóbulos inferiores, varios agrupados, asociados a bandas parenquimatosas periféricas. Atelectasias bibasales. Opacidad en vidrio esmerilado en el lóbulo inferior derecho. No se observa derrame pleural. Corazón de tamaño normal. Calcificaciones coronarias. Grandes vasos mediastínicos de trayecto y calibre normales. Ateromatosis cálcica aórtica y de vasos supraaórticos. Linfonodo subcarinal de hasta 14 mm, con calcificaciones centrales. Hay otros linfonodos mediastínicos también parcialmente calcificados, ninguno mayor a 10 mm. Linfonodos hiliares de hasta 10 mm. Esqueleto torácico sin lesiones traumáticas ni infiltrativas evidentes.
Impresión: Compromiso nodular pulmonar de predominio en lóbulos superiores asociado a linfonodos mediastínicos parcialmente calcificados, lo que plantea el diagnóstico de neumoconiosis (¿silicosis?). Enfisema pulmonar. Atelectasias y vidrio esmerilado en lóbulo inferior derecho, posiblemente residual inflamatorio. Ateromatosis aorto-coronaria y de vasos supraaórticos.